TC de tórax

Hallazgos:
En la pared torácica anterior derecha existe una colección hemática en el plano intermuscular de los pectorales, que mide 10 x 4.4 cm. no se demuestra evidencia de sangrado activo durante la fase arterial por este estudio. Aorta y arteria pulmonar de calibre normales. Corazón de tamaño conservado. No hay derrame pericárdico. Moderado derrame pleural bilateral, con componente hemático a derecha. Traquea y bronquios principales permeables. Pulmones poco insuflados, con extensa condensación atelectásica de los segmentos basales de ambos lóbulos inferiores y varios focos peribronquiales en vidrio esmerilado en los lóbulos superiores, probablemente inflamatorios. Leve enfisema paraseptal en lóbulos superiores. Sonda enteral por esófago torácico con extremo distal dirigido hacia el abdomen. Vía venosa central derecha con extremo distal en vena cava superior.

Impresión diagnóstica:
Gran hematoma de la pared torácica anterior derecha. Derrame pleural bilateral, con componente hemático a derecha. Atelectasia de ambos lóbulos inferiores, pequeños focos de consolidación peribronquiales en lóbulos superiores, leve enfisema.